TC de tórax
Hallazgos: Aorta torácica de calibre normal, con moderada calcificación del arco. La arteria pulmonar dilatada, alcanza 32 mm. No se demostró adenopatía mediastínica. Corazón de tamaño conservado, derrame pericárdico de leve cuantía. Calcificación de arterias coronarias. Tráquea, bronquios principales permeables. Pulmones poco expandidos, con atelectasia pasiva total del LII y subtotal del LID. No se demostró nódulos o masas pulmonares sospechosos. Derrame pleural bilateral, a derecha y moderado a la izquierda, en este estudio no contrastado no se observan nódulos pleurales. Imagen sugerente de un lóculo de derrame pleural posterosuperior izquierdo. No se demostró lesión ósea sospechosa.
Impresión: Derrame pleural bilateral, mayor la izquierda. Atelectasia bibasal. Ateromatosis calcificada aortocoronaria. Leve derrame pericárdico.